Informe de TC de tórax
Hallazgos: En el territorio vascular pulmonar todos los vasos explorados presentan calibre normal, sin defectos de llene que sugieran tromboembolismo. Como principal hallazgo al examen se observa un engrosamiento destacado de septos interlobulillares y del intersticio peribroncovascular bilateralmente, mayor a derecha, compatible con linfangitis carcinomatosa. En el lóbulo medio se observan al menos 3 nódulos, el mayor de ellos de 8 mm. Moderado derrame pleural bilateral. No se puede descartar que este derrame corresponda a un derrame neoplásico dado el engrosamiento nodular de la superficies de la cisura. Grandes vasos de configuración y calibre conservado. El diámetro de la arteria pulmonar es de 2.5 cm. Corazón de tamaño normal. No se observan linfonodos mediastínicos aumentados de tamaño. Lesiones líticas en el esqueleto axial, costales y esternales compatibles con compromiso secundario. Masa en la mama izquierda, lobulada, sugerente de una lesión neoplásica.
Impresión diagnóstica: Examen negativo para tromboembolismo pulmonar. Masa mamaria izquierda sugerente de una lesión neoplásica. Hallazgos compatibles con linfangitis carcinomatosa. Derrame pleural bilateral. Metástasis óseas.